Tomografía computada de tórax

Descripción de hallazgos:
Se logra adecuado contraste a nivel de arteria pulmonar y ramas segmentarias. Examen parcialmente evaluable dado por artefactos de movimiento del paciente. En estas condiciones se observan defectos de llene central en ramas segmentarias basales del LID compatibles con trombos Arteria pulmonar a nivel de la bifurcación de calibre normal. Cámaras cardiacas de tamaño normal, sin desviación de septo y con relación VD/VI menor a 1. Árbol tráqueo-bronquial principal permeable. Grandes vasos mediastínicos de trayecto y calibre normal. Calcificaciones parietales de aorta y vasos supraaorticos. Calcificaciones en arterias coronarias. No se observan imágenes de condensación ni nódulos sospechosos. No se observa derrame pleural. No se observan linfonodos mediastínicos aumentados de tamaño. Nódulos tiroideos bilaterales. No se observan lesiones óseas destructivas.

Impresión:
Examen compatible para tromboembolismo pulmonar, sin signos de sobrecarga del ventrículo derecho. Ateromatosis aortica, de vasos supraaórticos y arterias coronarias. Nódulos tiroideos bilaterales.